Tomografía computada de tórax
Hallazgos: Árbol tráqueo bronquial principal permeable, con algunas secreciones endotraqueales. Parénquima pulmonar sin imágenes de condensación ni nódulos sospechosos. Leve cambios cicatriciales apicales izquierdos. No se observa linfonodos mediastínicos aumentados de tamaño. Corazón de tamaño normal. Pericardio sin alteraciones. Grandes vasos mediastínicos de trayecto y calibre normales. No se observa derrame pleural. Esqueleto torácico sin evidencias de lesión destructiva.
Impresión diagnóstica: Examen sin evidencias de diseminación torácica de primario conocido.